TC de tórax
Descripción de hallazgos: Adecuado contraste de la arteria pulmonar y sus ramas, no se identificaron defecto de llenado que sugieran trombos. El tronco de la arteria pulmonar de calibre normal, mide 27 mm. Calcificaciones parietales aórticas. Corazón de tamaño conservado. No se observa derrame pericárdico. Calcificaciones en arterias coronarias. Hernia hiatal por deslizamiento. Engrosamiento parietal concéntrico del tercio superior del esófago torácico, asociado a una pequeña adenopatía de 6 mm paraesofágica superior izquierda. No se observa derrame pleural. Tampoco se identificaron adenopatías mediastínicas. Vía aérea principal permeable. Pulmones hipoinsuflados. No se observa focos de condensación ni nódulos de carácter sospechoso. Bandas atelectásicas bibasales. Hernia de la línea media supraumbilical con contenido adiposo y asas intestinales, parcialmente visible en este estudio. Ascenso de la cúpula frénica derecha. Sin lesiones óseas de carácter agresivo.
Impresión: Sin evidencias de tromboembolismo pulmonar. Hernia hiatal. Engrosamiento parietal del esófago proximal, que puede ser e origen inflamatorio o neoplásico. Ateromatosis aortocoronaria. Hernia de la línea media supraumbilical.